TC de tórax
Hallazgos: Artefacto por movimiento respiratorio y cardíaco, que disminuye la calidad de imagen. Árbol traqueo-bronquial principal permeable. Extremo distal de cánula endotraqueal en posición baja. No se observa defectos de llene en el árbol arterial pulmonar compatibles con trombos. Tronco de la arteria pulmonar dilatado, mide 37 mm de diámetro transverso. Las ramas principales también están dilatadas y sufren amputación brusca hacia la periferia. Corazón de tamaño aumentado a expensas de las aurículas, la izquierda con calcificaciones parietales. Prótesis valvular mitral mecánica. Persiste adherido a la pared posterolateral de la aurícula izquierda trombo de 46 mm. Aorta de calibre conservado. Sin áreas de estenosis, dilatación ni imágenes sugerentes de flap de disección. No se observa linfonodos mediastínicos aumentado de tamaño. No se observa derrame pericárdico. Derrame pleural laminar bilateral. Atelectasia en los segmentos basales posteriores de las bases pulmonares. Esqueleto torácico sin lesiones óseas destructivas. Alambres de esternotomía continuos. Sonda enteral avanzada abdomen. Catéter central derecho sin cambios de posición.
Impresión: Tubo endotraqueal en posición baja. Cardiomegalia con dilatación de las aurículas, persiste trombo cavitario en aurícula izquierda. Signos de hipertensión pulmonar. Atelectasias bibasales y derrame pleural laminar.